TC de tórax

Descripción de hallazgos:
Árbol traqueo-bronquial principal permeable. Signos de lobectomía superior izquierda. Clips quirúrgicos en hilio izquierdo. No se observa imágenes de condensación. Los nódulo sólidos descritos en examen previo de 4 mm en segmento anterior de lóbulo superior derecho (imagen 167), paracisural derecho de 5 mm (imagen 244) y basal anterior izquierdo de 4 mm (imagen 138) no presentan variaciones. No se observa nuevos nódulos. Corazón de tamaño normal. Mínimo derrame pericárdico, ya descrito en exámenes previos. Grandes vasos mediastínicos de calibre y trayecto normales. No se observa linfonodos mediastínicos aumentados de tamaño. Espondilosis dorsal. Sin lesiones óseas traumáticas ni infiltrativas. Reservorio de quimioterapia sobre el pectoral mayor derecho, con extremo en vena cava superior.

Impresión:
Pequeños nódulos pulmonares, de naturaleza indeterminada, sin cambios.